Hallazgos:
Tráquea y bronquios fuentes permeables. Lesión sólida homogenea endobronquial de 21 mm, sin calcificaciones, que ocupa gran parte del lumen de la bifurcación de los segmentos basales anterior y lateral del LID, determinando atelectasia de los segmentos distales. Tenues opacidades en vidrio esmerilado en los segmentos basales posterior y basal lateral del lóbulo inferior derecho. Superficies pleurales y pericardio sin alteraciones. Corazón de tamaño normal. Principales vasos mediastínicos de calibre y trayecto normales. Linfonodo hiliar derecho de 7 mm. Esqueleto toráxico sin lesiones traumáticas ni infiltrativas evidentes.

Impresión:
Nódulo sólido endobronquial derecho con atelectasia distal, que pudiera ser de origen neoplásico. Vidrio esmerilado basal derecho que puede corresponder a un proceso inflamatorio.